Informe de TC de tórax
Antecedentes clínicos: Neoplasia tiroidea operada e irradiada.
Hallazgos: Tráquea y bronquios permeables. Pequeña tráquea se le. No se observan focos de condensación. Nódulo de morfología triangular en el lóbulo medio, de aspecto benigno. Nódulo de 2 mm en el lóbulo inferior izquierdo (imagen 162). Nódulo de 2 mm adyacente a superficie diafragmática (imagen 80). Superficies pleurales sin engrosamientos o derrame. Aorta torácica y arteria pulmonar de calibre conservado. Corazón de tamaño normal. No se observan adenopatías hiliares o mediastínicas. Linfonodos cervicales inferiores y axilares normales. Estructura ósea sin lesiones destructivas o infiltrativas.
Impresión diagnóstica: Pequeños nódulos pulmonares de aspecto benigno.